Hallazgos: Traquea y bronquios principales permeables. Atelectasia del lóbulo medio asociado a condensación. En el lóbulo superior derecho se observa una condensación sub pleural, de aspecto espiculado alargada, que se extiende hacia anterior y posterior en este lóbulo y contacta con la condensación del lóbulo medio. Disminución de volumen y condensación subpleural del lóbulo inferior derecho. Quiste de 3,2 cm en el lóbulo superior derecho. Derrame pleural derecho con hiperdensidad de la superficie pleural secundario a pleurodesis. En el lóbulo superior izquierdo se observan tres nódulos, el mayor de ellos de 5 mm y en el lóbulo inferior izquierdo un nódulo de 3 y otro de 6 mm, este último con densidad en vidrio esmerilado. Grandes vasos de configuración y calibre normal. Corazón de tamaño conservado. Linfonodo retrocrural aumentado de tamaño con un diámetro de 9 mm. Engrosamiento de aspecto nodular de la glándula suprarrenal izquierda con un diámetro de 2,4 cm. La glándula suprarrenal derecha también presenta un leve engrosamiento.
Impresión: Atelectasia y condensación del lóbulo medio, asociado a imágenes de ocupación del espacio aéreo de ubicación periférica en el lóbulo superior que pudieran corresponder al compromiso neoplásico primario. Atelectasia y condensación subpleural en lóbulo inferior derecho. Nódulos pulmonares izquierdos de aspecto tomográfico indeterminado. Derrame pleural derecho con cambios secundarios a pleurodesis. Linfonodo retrocrural aumentado de tamaño. Engrosamiento nodular de las glándulas suprarrenales, mayor a izquierda.